TC de tórax
Descripción de hallazgos: Vía aérea principal permeable. Secreciones en la tráquea y bronquio fuente izquierdo. Pequeños focos de relleno alveolar en las regiones apicales de los lóbulos superiores, de predominio a derecha. Atelectasias de los segmentos basal posterior y lateral de los lóbulos inferiores. Leve enfisema de predominio paraseptal en ambas regiones apicales, mayor a derecha. Leve derrame pleural bilateral. Pericardio sin alteraciones. Corazón de tamaño normal. Grandes vasos mediastínicos de trayecto y calibre normales. El tronco de la arteria pulmonar mide 28 mm. Ateromatosis cálcica aórtica y arterias coronarias. No observo adenopatías mediastínicas. Aumento difuso de densidad del esqueleto torácico y abdominal, inespecífico, no observo lesiones óseas traumáticas ni destructivas.
Impresión: Opacidades de relleno alveolar en lóbulos superiores de aspecto inflamatorio-infeccioso. Leve enfisema pulmonar. Derrame pleural bilateral de leve cuantía. Ateromatosis aortocoronaria.